Informe de TC de tórax
Descripción de hallazgos: Examen técnicamente adecuado, con buena opacificación de la arteria pulmonar y sus ramas. Defecto de llene central en las ramas de la arteria pulmonar para la língula y el LII, las cuales observan además dilatadas. También se identifica otro defecto de llene en el tronco intermedio para el LID, con extensión hacia ramas para los segmentos basales lateral y anterior. Tronco de la arteria pulmonar de 22 mm de diámetro. Cámaras cardiacas de tamaño conservado, con relación VD/VI < 1. Discreto aplanamiento del septo interventricular, que puede reflejar algún grado de sobrecarga. No se observa reflujo de contraste hacia las venas hepáticas. Grandes vasos mediastínicos de calibre y trayecto normales. No se observan linfonodos mediastínicos aumentados de tamaño. Superficies pleurales y pericardio sin alteraciones. Árbol traquebronquial principal permeable. Pulmones sin imágenes de condensación ni nódulos sospechosos. Esqueleto torácico sin lesiones óseas infiltrativas.
Impresión: Tromboembolismo pulmonar agudo que compromete ramas de la arteria pulmonar para la língula, lóbulo inferior izquierdo y tronco intermediario para el lóbulo inferior derecho.